TC de tórax
Descripción de hallazgos: Árbol traqueobronquial principal permeable. Nódulo sólido poligonal de 2 mm en segmento basal anterior del lóbulo inferior derecho (imagen 164 serie 1), con aspecto de linfonodo intrapulmonar. No se observa otros nódulos pulmonares. Como variante anatómica se observa cisura accesoria en el lóbulo inferior izquierdo. Superficies pleurales y pericardio sin alteraciones. Corazón de tamaño normal. Drenaje venoso pulmonar anómalo del lóbulo superior derecho al aspecto posterolateral de la vena cava superior, justo sobre la arteria pulmonar derecha. Restantes vasos del mediastino de calibre normal, permeables. Linfonodos mediastínicos de tamaño normal. No se identifica lesiones de carácter infiltrativo en esqueleto torácico. Catéter de quimioterapia con reservorio sobre pectoral mayor derecho con extremo distal en vena cava superior. Pequeños nódulos mamarios bilaterales con calcificación excéntrica. HALLAZGOS: Sin evidencia de diseminación secundaria. Drenaje venoso pulmonar anómalo parcial derecho del lóbulo superior a vena cava superior.